TC de tórax

Descripción de hallazgos:
Tráquea y bronquios principales permeables. No hay nódulos sospechosos ni masas pulmonares. No hay derrame pleural ni pericárdico. En el mediastino no se demostró adenopatías, el corazón y los grandes vasos son de calibre y trayecto normales. En la estructura ósea no se demostró lesiones sospechosas.

Impresión diagnóstica:
Sin evidencias de compromiso neoplásico secundario en el tórax.